Hallazgos: Contraste adecuado de la arteria pulmonar y sus ramas, no se observaron defectos de llenado compatible con trombos. Tronco de la arteria pulmonar de calibre normal. Corazón con dilatación de la aurícula izquierda. No se observan trombos intracavitarios ni derrame pericárdico. Persiste leve derrame pleural bilateral. No se observaron adenopatías. Vía aérea principal permeable. El compromiso pulmonar bilateral extenso de predominio periférico de todos los lóbulos permanece similar en extensión, algunas áreas de vidrio esmerilado ahora corresponden a condensación en la periferia de los lóbulos superiores, especialmente a izquierda y en los lóbulos inferiores. Acuñamiento anterior del cuerpo vertebral D3. Resto del examen sin nuevos hallazgos que consignar.
Impresión: Sin evidencias de tromboembolismo pulmonar.